Tomografía computada de tórax
Hallazgos: Vía aérea principal permeable. Persiste opacidad parenquimatosa periférica triangular asociada a algunos fenómenos de retracción en el segmento dorsal posterior del lóbulo inferior derecho sin cambios. Los nódulos del LSD que habían aumentado de tamaño actualmente se observan cavitados. Pequeño nódulo de 3 mm en el segmento lateral del lóbulo medio, no visible en examen previo. El resto de los nódulos no presenta cambios. No se observa derrame pleural ni neumotórax. Grandes vasos mediastínicos de calibre normal. Corazón de tamaño normal. Linfonodos mediastínicos de tamaño normal.
Impresión diagnóstica: Cavitación de los nódulos pulmonares que habían aumentado de tamaño y aparición de un nódulo en el lóbulo medio, compatibles con metástasis. Resto de los nódulos de similar tamaño.